Hallazgos: Examen técnicamente adecuado, con buena opacificación de la arteria pulmonar y sus ramas. No se observan defectos de llene en el árbol arterial pulmonar compatibles con trombos. Tronco de la arteria pulmonar de 20 mm de diámetro. Cámaras cardiacas de tamaño conservado, con relación VD/VI < 1. No se observa derrame pericárdico. Ateromatosis aórtica con presencia de placas de aspecto ulcerado en arco aórtico y aorta descendente. Dilatación aneurismática de la aorta abdominal, mide hasta 28 mm de diámetro. Resto de los grandes vasos mediastínicos sin alteraciones. No se observan linfonodos mediastínicos aumentados de tamaño. Árbol traqueo-bronquial principal permeable. Pequeñas opacidades en vidrio esmerilado mal definidas en lóbulo medio, segmento anterior del LSD y língula, inespecíficas. Foco de condensación y atelectasia pasiva de segmentos basales del LII. Derrame pleural izquierdo leve. Catéter yugular derecho con extremo en vena cava superior. Sonda enteral con extremo en estómago. Tubo traqueal con extremo a 36 mm de la carina. En cortes de abdomen superior en retroperitoneo se identifican imágenes nodulares de 26 y 17 mm que pudiesen corresponder a adenopatías o a nódulos suprarrenales.Marcado aumento de la densidad de planos grasos a este nivel.
Impresión diagnóstica: Examen sin evidencias de tromboembolismo pulmonar. Foco de condensación y atelectasia pasiva en LII. Derrame pleural izquierdo leve. Ateromatosis aórtica con placas de aspecto ulcerado en arco aórtico y aorta descendente. Dilatación aneurismática de la aorta abdominal. Imágenes nodulares en retroperitoneo que pudiesen corresponder a adenopatías o a nódulos suprarrenales.Aumento de la densidad de planos grasos.Se sugiere caracterizar con tomografia computada de abdomen y pelvis.